TC DE TÓRAX
DESCRIPCIÓN DE HALLAZGOS: Vía aérea principal permeable. No se observa foco de condensación. Opacidades reticulares pulmonares bilaterales asociado a vidrio esmerilado, de distribución periférica y predominio en lóbulos superiores. Leve enfisema paraseptal, mayor en los lóbulos superiores. Fenómenos atelectásicos bibasales. Derrame pleural laminar izquierdo. Grandes vasos mediastínicos permeables y de calibre conservado. Cámaras cardíacas de tamaño normal. Extenso derrame pericárdico, con bolsillo mayor de 21 mm, asociado a engrosamiento y realce de las hojas pericárdicas. Linfonodos mediastínicos paratraqueales superiores e inferiores bilaterales, subaórticos, subcarinales, hiliares bilaterales y paraesofágicos aumentados de tamaño hasta 16 mm. Algunos linfonodos retroperitoneales izquierdos menores de 10 mm. Esqueleto torácico sin lesiones destructivas.
IMPRESIÓN: Severo derrame pericárdico y signos tomográficos de pericarditis. Adenopatías mediastínicas e hiliares bilaterales. Derrame pleural laminar izquierdo. Enfisema pulmonar y signos de enfermedad pulmonar difusa con fibrosis, de patrón inconsistente con UIP.